Hallazgos:
Aorta torácica de calibre y trayecto conservado en todos sus segmentos, con diámetro máximo 32 mm en segmento ascendente. No se identifican imágenes sugerentes de hematoma intramural ni flaps de disección. Troncos vasculares supraórtico permeables y de configuración habitual, sin alteraciones parietales significativas. Tronco de la arteria pulmonar de calibre normal. Corazón de tamaño normal. Pericardio fino, sin derrame. Superficies pleurales sin alteraciones. Árbol traqueobronquial principal permeable. No se identifican focos de condensación ni nódulos sospechosos. Bandas atelectásicas bibasales y en segmento anterior del lóbulo superior derecho. Escasas opacidades lineales subpleurales en el aspecto posterior de ambos lóbulos inferiores, que impresionan en contexto hipoventilatorio. No se identifican linfonodos mediastínicos aumentado de tamaño. Esqueleto torácico sin lesiones óseas de aspecto agresivo. Disminución difusa de la densidad hepática, compatible con esteatosis.

Impresión diagnóstica:
Examen sin evidencia de síndrome aórtico agudo. Esteatosis hepática.